Hallazgos: Árbol tráqueo-bronquial principal permeable. Grandes vasos mediastínicos de trayecto y calibre normal. Placas ateromatosas calcificadas en aorta y arterias coronarias. Pulmones bien insuflados, sin imágenes de condensación. Se observan múltiples nódulos pulmonares de distribución perilinfática de predominio en lóbulos superiores y segmentos superiores de ambos lóbulos inferiores. En el segmento apicoposterior del LSI se observa una lesión ovalada de 33 mm de diámetro mayor, con calcificaciones nodulares en su espesor. No se observa derrame pleural. En mediastino medio se observa numerosos linfonodos, varios calcificados, todos menores de 10 mm en el eje menor.. Corazón de tamaño normal.
Impresión: Enfermedad pulmonar nodular de distribución perilinfatica con compromiso predominante de los lóbulos superiores compatible con enfermedad granulomatosa. El diagnostico diferencial incluye Sarcoidosis vs Neumoconiosis. La lesión de mayor tamaño del lóbulo superior izquierdo posiblemente corresponde a coalescencia de nódulos de la misma naturaleza. Ateromatosis cálcica de aorta y arterias coronarias.